TC DE TÓRAX

DESCRIPCIÓN DE HALLAZGOS:
Examen técnicamente adecuado, con buena opacificación de la arteria pulmonar y sus ramas. No se observan defectos de llene en el árbol arterial pulmonar compatibles con trombos. Tronco de la arteria pulmonar de 26 mm de diámetro. Corazón aumentado de tamaño, con discreta hipertrofia del septo interventricular, el que mide hasta 15 mm., mantiene adecuada relación VD/VI < 1. Grandes vasos mediastínicos sin alteraciones. No se observan linfonodos mediastínicos aumentados de tamaño. Árbol traqueo-bronquial principal permeable. Pequeño foco de condensación basal posterior izquierdo con leve derrame pleural ipsilateral, que se extiende por la cisura mayor.

IMPRESIÓN DIAGNÓSTICA:
Examen sin evidencias actuales de tromboembolismo pulmonar. Pequeño foco de condensación basal posterior izquierdo con leve derrame pleural ipsilateral. Cardiomegalia con discreta hipertrofia del septo interventricular.